Descripción de hallazgos: Se compara con TAC previo del 25 del 11 del 2009. Los nódulos pulmonares bilaterales descritos en dicho examen no presentan variaciones en tamaño. No se han agregado nuevos nódulos pulmonares. El árbol traqueo bronquial principal se observa permeable. Las estructuras vasculares mediastínicas no presentan alteraciones. Llama la atención el aumento del tejido tímico en mediastino anterior en comparación con TAC previo. No observo linfonodos mediastínicos aumentado de tamaño. Cámaras cardiacas de tamaño normal. No se observa derrame pleural. No se observa derrame pericárdico.
Impresión: Nódulos pulmonares bilaterales de naturaleza indeterminada, estables en tamaño. Aumento del tejido tímico en mediastino anterior ¿hiperplasia tìmica?